Informe de TC de tórax
Hallazgos: Árbol traqueo-bronquial principal permeable. Bronquiectasias cilíndricas en ambas bases pulmonares. Pulmones adecuadamente insuflados, sin imágenes de condensación Nódulos pulmonares sólidos bilaterales con predominio a izquierda de 6 mm en el segmento lingular superior, 6mm basal medial, 11 mm en el segmento basal lateral y a derecha 6 mm en el segmento superior del lóbulo. Superficies pleurales y pericardio sin alteraciones. Corazón de tamaño normal. Grandes vasos mediastínicos de trayecto y calibre normales. Ateromatosis cálcica de la aorta y de arterias coronarias. Tronco de la arteria pulmonar mide 32 mm. Linfonodos mediastínicos prominentes en ninguno de ellos de mas de10 mm. Esqueleto torácico sin lesiones.
Impresión: Nódulos pulmonares sólidos bilaterales, de aspecto metastásico Ateromatosis cálcica y de arterias coronarias. Dilatación del tronco de la arteria pulmonar. Bronquiectasias cilíndricas bibasales.